Hallazgos: Tráquea y bronquios principales permeables. Pulmones adecuadamente insuflados. No se observan focos de condensación ni nódulos sospechosos. Opacidades en vidrio esmerilado subpleurales bibasales, posiblemente hipoventilatorias. Superficies pleurales sin alteraciones. Corazón de tamaño normal. Pericardio sin alteraciones. Grandes vasos mediastínicos de calibre y trayecto normal. Tenue calcificación del plano valvular aórtico y de la aorta descendente. No se observan linfonodos aumentados de tamaño. Hernia hiatal, con ascenso del fondo gástrico. Cambios degenerativos de la columna dorsal. Pequeño linfonodo calcificado, supraclavicular izquierdo, sin cambios.
Impresión diagnóstica: Leve ateromatosis aórtica. Resto sin cambios significativos.